TC de tórax
Hallazgos: Árbol traqueo-bronquial principal permeable. Focos de opacidad en vidrio esmerilado en el LSI, mayor en el segmento apical, asociados a engrosamiento de septos interlobulillares, hallazgos compatibles con contusión pulmonar. Atelectasias subsegmentarias el LSD y ambos lóbulos inferiores. Leve derrame pleural bilateral, con áreas espontáneamente densas, que puede corresponder a hemotórax. Tronco de la arteria pulmonar de 37 mm de diámetro. Restantes grandes vasos mediastínicos sin alteraciones. Linfonodos mediastínicos de tamaño normal. Corazón de tamaño normal. Pericardio sin alteraciones. Pequeña hernia hiatal por deslizamiento. Fractura oblícua no desplazada de la porción cefálica del cuerpo del esternón. Fracturas desde el quinto a noveno arcos costales anteriores izquierdos, con cabalgamiento de los segmentos óseos, mayor a nivel del octavo arco costal. Fractura por estallido del cuerpo vertebral L1, con leve desplazamiento posterior de un fragmento óseo hacia el canal raquídeo.
Impresión diagnóstica: Fractura no desplazada del cuerpo del esternón. Fracturas desde el quinto a noveno arcos costales anteriores izquierdos, con cabalgamiento de los segmentos óseos, mayor a nivel del octavo arco costal. Fractura por estallido del cuerpo vertebral L1. Focos de contusión pulmonar en el LSI. Leve derrame pleural bilateral que puede corresponder a hemotórax.